Tomografía computada de tórax

Hallazgos:
Examen técnicamente adecuado, con buena opacificación de la arteria pulmonar y sus ramas. No se observan defectos de llene en el árbol arterial pulmonar compatibles con trombos. Tronco de la arteria pulmonar de 21 mm de diámetro. Cámaras cardiacas de tamaño conservado, con relación VD/VI < 1. Grandes vasos mediastínicos sin alteraciones. No se observan linfonodos mediastínicos aumentados de tamaño. Superficies pleurales y pericardio sin alteraciones. Árbol traqueo-bronquial principal permeable. Quiste del espacio aéreo de 12 mm en la cisura pulmonar derecha. No se identifican imágenes de condensación ni nódulos mayores de 6 mm. Esqueleto torácico sin lesiones traumáticas ni infiltrativas evidentes. Enfisema de las partes blandas de la región axilar e infraclavicular izquierdas, con extensión perivascular adyacente a la arteria subclavia.

Impresión:
Examen sin evidencias de tromboembolismo pulmonar ni embolias. Enfisema de partes blandas de la región axilar infraclavicular izquierda.